TC de tórax
Descripción de hallazgos: Examen técnicamente adecuado, con buena opacificación de la arteria pulmonar y sus ramas. No se observan defectos de llene en el árbol arterial pulmonar compatibles con trombos. Tronco de la arteria pulmonar de 22 mm de diámetro. Cámaras cardiacas de tamaño conservado, con relación VD/VI < 1. Grandes vasos mediastínicos sin alteraciones. Placas ateroma parcialmente calcificadas en el arco aórtico, aorta descendente, vasos supraaórticos y en arteria coronaria. No se observan linfonodos mediastínicos aumentados de tamaño. Leve derrame pleural izquierdo. Pericardio sin alteraciones. Árbol traqueo-bronquial principal permeable. Leve engrosamiento bronquial difuso bilateral, bronquiectasias y bronquiolectasias por tracción de predominio bibasal, con algunos tapones mucosos. Leve- Moderado enfisema centroacinar de predominio lóbulos superiores. Moderado engrosamiento reticular subpleural con gradiente ápicobasal y panalización en ambas bases, asociado a algunas áreas con opacidades en vidrio esmerilado de predominio periféricas y bilaterales. Esqueleto torácico sin lesiones.
Impresión diagnóstica: Examen sin evidencias de tromboembolismo pulmonar. Enfermedad pulmonar intersticial difusa con elementos de fibrosis asociado a engrosamiento bronquial, tapones mucosos y a opacidades de esmerilado que impresionan corresponder a un proceso inflamatorio infeccioso concomitante. Enfisema centro acinar. Leve derrame pleural izquierdo. Ateromatosis aortocoronaria.